Descripción de hallazgos:
Vía aérea principal permeable, con paredes algo engrosadas y presencia de algunas secreciones en tráquea y tapones mucosos en bronquios segmentarios de lóbulos inferiores. Enfisema pulmonar paraseptal sustancial y centrolobulillar confluente, sin cambios significativo respecto a estudios previos. No se identifican focos de condensación. Persisten la atelectasia del segmento basal posterior del LII y el engrosamiento septal asociado a opacidades en vidrio esmerilado del segmento basal posterior del LSD. Nódulo espiculado del segmento superior del LII conocido sin cambios de tamaño. Nódulo en vidrio esmerilado de 6 mm en el segmento superior del LID (imagen 115) no evidente en estudio previo. Nódulos pulmonares calcificados en ambos ápices y segmento superior del LSD de hasta 9 mm. Leve derrame pleural bilateral, mayor a izquierda, sin cambios significativos. No se identifica neumotórax. Corazón aumentado de tamaño. Calcificaciones de la válvula aórtica y arterias coronarias. Grandes vasos mediastinicos de trayecto normal. Aneurisma sacular del arco aórtico, sin cambios de calibre. Ateromatosis cálcica aórtica y de vasos supraaórticos. Tronco de la arteria pulmonar de hasta 30 mm, con dilatación de la rama lobar derecha. No se identifican adenopatías mediastínicas. Aumento difuso de la densidad ósea sin cambios. No se identifican lesiones óseas traumáticas ni destructivas. Catéter venoso central con trayecto en vena cava inferior y extremo en atrio derecho, sin cambios de posición.

Impresión:
Enfisema pulmonar paraseptal sustancial y centrolobulillar confluente. Nódulo espiculado del segmento superior del LII, de aspecto sospechoso, sin variaciones. Pequeño nódulo en vidrio esmerilado en el segmento superior del LID de probable etiología inflamatoria. Leve derrame pleural bilateral, mayor a izquierda sin cambios. Extensa enfermedad ateromatosa aortocoronaria y aneurisma sacular del arco aórtico sin cambios.